TC de tórax
Hallazgos: Examen limitado por dificultad de adquisición de imagen por condición clínica del paciente y artefacto de movimiento. Árbol tráqueo-bronquial principal permeable. Grandes vasos mediastínicos de trayecto y calibre normal. En las condiciones antes descritas, se observa un patrón reticular de predominio basal bilateral, asociado a bronquiectasias por tracción. No se observo panalización. Áreas de vidrio esmerilado en los segmentos apical y posterior del lóbulo superior derecho. No se observa derrame pleural. No se observa linfonodos mediastínicos aumentados de tamaño. Corazón de tamaño normal. Ateromatosis cálcica aórtico-coronarias. Esqueleto óseo sin lesiones traumáticas ni destructivas. Hígado de bordes nodulares e hipertrofia relativa del lóbulo hepático izquierdo, compatibles con signos de daño hepático crónico. Colelitiasis.
Impresión diagnóstica: Enfermedad pulmonar intersticial difusa con patrón posible de UIP. Focos de vidrio esmerilado en el lóbulo superior derecho que pudiesen estar en el contexto de un cuadro inflamatorio-infeccioso. Ateromatosis cálcica aórtico-coronarias Signos de daño hepático crónico. Colelitiasis.